TC de tórax

Descripción de hallazgos:
Vía aérea principal permeable. Cambios postquirúrgicos en segmento anterior del LSI. Persisten los dos nódulos descritos en LSD, no mayores de 3 mm sin variaciones. No se observan nuevos nódulos. Cicatriz parenquimatosa post-quirúrgica en el LSI. No se observa imágenes de condensación. Superficie pleural y pericardio sin alteraciones. No se observa derrame pleural. Timo de grosor levemente aumentado (16 mm), de bordes lisos y sin efecto de masa. Grandes vasos mediastínicos y supra-aórticos de calibre y trayecto conservados. Arco bovino como variante anatómica. Corazón de tamaño normal. Linfonodos mediastínicos normales. Esqueleto torácico sin lesiones destructivas. Esteatosis hepática difusa.

Impresión:
Nódulos pulmonares estables en tamaño y número durante más de dos años. Hiperplasia tímica. Esteatosis hepática difusa.